Tomografía computada de tórax

Hallazgos:
Traquea y bronquios permeables, de calibre conservado. Parénquima pulmonar sin focos de condensación ni nódulos. No se observa derrame pleural. Grandes vasos mediastínicos de trayecto y calibre conservado. Corazón de tamaño normal. Disminución del diámetro antero - posterior del tórax, con rotación horaria del esternón en la región inferior y un índice de Haller de 2.5.

Impresión:
Pectus excavatum.